Tomografía computada de tórax

Antecedentes clínicos:
Derrame paraneumónico.

Hallazgos:
Catéter de drenaje pleural en la base hemitórax izquierdo. Mínimo derrame pleural. Condensación y atelectasia en el lóbulo inferior izquierdo. Banda atelectásicas en el lóbulo superior izquierdo y lóbulo inferior derecho. Pequeños nódulos agrupados en el segmento apical del lóbulo superior derecho, de hasta 5 mm No se observa neumotórax. Aorta de trayecto y calibre conservado. Arteria pulmonar de calibre normal. Corazón normal. Signos inflamatorios en el tejido adiposo epipericárdico basal izquierdo. Linfonodos hiliares y mediastínicos de tamaño normal. Adenopatía aislada en la cadena mamaria izquierda. Estructura ósea sin lesiones. Colelitiasis.

Impresión diagnóstica:
Mínimo derrame pleural izquierdo residual. Pequeños nódulos agrupados en el lóbulo superior derecho, posiblemente inflamatorios. Atelectasia y condensación del lóbulo inferior izquierdo. En el diagnóstico etiológico se cabe mencionar una TBC.